Descripción de hallazgos: Tráquea y bronquios permeables, de calibre conservado. Parénquima pulmonar de estructura normal, sin nódulos. Bandas lineales de aspecto cicatricial en el lóbulo inferior izquierdo y lingula. No se observa derrame pleural. Grandes vasos de trayecto y calibre conservado. No hay evidencias de tromboembolismo pulmonar. Corazón de tamaño normal. Pericardio sin alteraciones. Linfonodo paracardíaco de 8 mm, sin cambios.. No se identifican lesiones óseas.